INFORME DE TC DE TÓRAX
HALLAZGOS: Enfermedad pulmonar difusa fibrosante caracterizada por reticulo intralobulillar con bronquiectasias por tracción, sin panal. El compromiso es mayor en los lóbulos superiores, de distribución central y periférica. Se asocia a opacidades en vidrio esmerilado y septos interlobulillares engrosados. Se aprecia una evidente progresión de compromiso con respecto a TAC previo. Pequeño foco de condensación lobulillar en el segmento anterior de lóbulo superior derecho Ha aparecido leve derrame pleural bilateral, mayor a izquierda. Discreto aumento de tamaño de las adenopatías mediastínicas Corazón aumentado de tamaño. Derrame pericárdico laminar. Edema del tejido celular subcutáneo de la pared torácica.
IMPRESIÓN DIAGNÓSTICA: Enfermedad pulmonar difusa fibrosante con patrón no consistente con UIP. El componente en vidrio esmerilado sugiere exacerbación de esta. Derrame pleural y derrame pericárdico.